TOMOGRAFÍA COMPUTADA DE TÓRAX

HALLAZGOS:
Árbol traqueo bronquial principal permeable. Grandes vasos mediastínicos de calibre normal, permeables. LInfonodos en espacio prevascular y subcarinal de hasta 14 mm (han aumentado de tamaño con respecto a examen previo). Nódulo pulmonar en el segmento apico posterior de 4 mm y otro en el mismo segmento de 2 mm subpleural sin cambios con respecto a examen previo. Nódulo basal derecho periférico, sin variaciones. Atelectasia basal derecha asociada a moderada cantidad de derrame pleural ipsi lateral. Corazón de tamaño normal. No se observa derrame pericárdico. Colección de 5 x 3.5 cm aproximadamente con material hemostático también en el sitio quirúrgico.

IMPRESIÓN:
Nódulos pulmonares sin cambios con respecto a examen previo. Moderado derrame pleural derecho asociado a atelectasias pasivas ipsi laterales. Colección hidroaérea a nivel del lóbulo hepático derecho en sitio de resección.